TC de tórax

Hallazgos:
Árbol traqueo-bronquial principal permeable. No observo imágenes de condensación. Nódulos sólidos cisurales izquierdos, con aspecto de linfonodos intrapulmonares. No se observa nódulos de morfología sospechosa. Vidrio esmerilado difuso peribroncovascular, de predominio en las bases, asociado bronquiectasias y bronquiolectasias por tracción, sin panalización, alteraciones simétricas, de distribución homogénea, que se acompañan de pérdida de volumen de los lóbulos afectados. La extensión del compromiso es mayor del 20% de parénquima pulmonar. Superficies pleurales y pericardio sin alteraciones. Corazón de tamaño normal. Leve dilatación del tronco arteria pulmonar, mide 31 mm. Calcificaciones parietales aórticas. Linfonodos mediastínicos normales. Dilatación del esófago distal. Esqueleto torácico sin lesiones de aspecto agresivo. HALLAZGOS: Enfermedad pulmonar intersticial difusa, compatible con NSIP fibrosa. Leve dilatación del tronco arteria pulmonar. Ateromatosis aórtica. Dilatación esofágica.